HALLAZGOS: Árbol tráqueo-bronquial principal permeable. Grandes vasos mediastínicos de trayecto y calibre normal. Pulmones bien insuflados, sin sombras de condensación. Nódulo calcificado en el lobulo superior izquierdo de 2 mm de diámetro. Nódulo de 3 mm de diámetro en el segmento apical del lobulo superior derecho. Nódulo de 4 mm de diámetro en el segmento superior del lobulo inferior derecho. No se observa derrame pleural. No se observa linfonodos mediastínicos aumentados de tamaño. Escaso remanente tímico en mediastino anterior. Corazón de tamaño normal.
IMPRESIÓN DIAGNÓSTICA: Nódulo calcificado de aspecto benigno en el lobulo superior izquierdo. Pequeños nódulos de naturaleza indeterminada en el pulmón derecho. No se observa evidencia de timoma. No es posible descartar hiperplasia tímica.